DESCRIPCIÓN DE HALLAZGOS:
Vía aérea principal permeable. Tubo traqueal con extremo a 29 mm de la carina. Focos de condensación que comprometen gran parte de los lóbulos inferiores y lóbulo medio. Derrame pleural laminar derecho y leve a izquierda. No se observa neumotórax. Aorta torácica de calibre normal. Leve aumento de calibre del tronco de la arteria pulmonar hasta 31 mm. Corazón de tamaño conservado. Algunos linfonodos supraclaviculares y mediastínicos menores de 10 mm. Linfonodo paracardíaco derechos de 9 mm. Catéteres venosos bilaterales con extremos en vena cava superior.

IMPRESIÓN DIAGNÓSTICA:
Focos de condensación de lóbulo medio y lóbulos inferiores compatibles con neumonia. Derrame pleural laminar derecho y leve a izquierda. Leve aumento de calibre del tronco de la arteria pulmonar.